TC de tórax
Antecedentes clínicos: Tumor maligno de la vejiga urinaria más cáncer gástrico. Etapificación. No se cuenta con tomografías previas de tórax.
Hallazgos: Vía aérea principal permeable, con engrosamiento difuso de las paredes bronquiales. No se observa focos de condensación. Opacidades reticulares subpleurales bilaterales de predominio basal, asociadas a leve engrosamiento septal, algunas bronquiolectasias por tracción y microcalcificaciones periféricas, algunos ramificadas, con aspecto de osificaciones dendriformes.No se observa panal. Leve enfisema pulmonar paraseptal. Nódulo pulmonar sólido en el segmento medial del lóbulo medio, de 6 mm (imagen 157). No se observa derrame pleural. Grandes vasos mediastínicos permeables y de calibre conservado. Placas de ateroma parietales aórticas y en troncos supraaórticos, parcialmente calcificadas. Corazón de tamaño normal. Calcificaciones coronarias. No se observa derrame pericárdico. No se identifica linfonodos mediastínicos mayores de 10 mm. No se observa lesiones óseas destructivas. Cambios degenerativos en columna vertebral.
Impresión: Enfermedad pulmonar difusa con elementos de fibrosis, con patrón de posible UIP. Pequeño nódulo pulmonar del lóbulo medio, de naturaleza indeterminada. Ateromatosis aortocoronaria. Leve enfisema pulmonar.